Tomografía computada de tórax

Hallazgos:
Árbol tráqueo-bronquial principal permeable. Traqueostomizado con tubo a 16 mm de la carina. Grandes vasos mediastínicos de trayecto y calibre normal. Pulmones presenta atelecatasias pasivas de segmentos posteriores asociados al derrame bilateral de apoderada cuantía. En ambos segmento apicales se observan nódulos bien delimitados el mayor de 10 mm a izquierda y el segundo de 6 mm. No se observa linfonodos mediastínicos aumentados de tamaño. Cardiomegalia global.

Impresión diagnóstica:
Derrame pleural bilateral de moderada cuantía. Cardiomegalia global. Nódulos pulmonares apicales bilaterales, pueden corresponder a implantes secundarios.